Tomografía computada de tórax

Hallazgos:
Árbol traqueo-bronquial principal permeable. Extenso vidrio esmerilado bilateral, simétrico y difuso, algo más confluente en ambos lóbulos superiores asociado a leve engrosamiento reticular intersticial. Superficies pleurales y pericardio sin alteraciones. Corazón de tamaño normal. Grandes vasos mediastínicos de trayecto y calibre normales. Múltiples adenopatías pretraqueales de hasta 14 mm, subcarinales y supraclaviculares. Esqueleto torácico sin lesiones. Incidentalmente se observa un cálculo vesicular de 25 mm y otro renal derecho de 6 mm, no obstructivo, y esplenomegalia.

Impresión diagnóstica:
Extenso vidrio esmerilado sugerente de infección por neumocistis jiroveci. Adenopatías mediastínicas y supraclaviculares. Colelitiasis. Litiasis renal derecha no obstructiva.